INFORME DE TC DE TÓRAX

DESCRIPCIÓN DE HALLAZGOS:
Árbol traqueobronquial principal permeable. No se observa imágenes de condensación. No han aparecido nódulos de aspecto sospechoso. Superficie pleural y pericardio sin alteraciones. Corazón de tamaño normal. Grandes vasos mediastínicos de calibre y trayecto conservados. Algunas placas ateromatosas hipodensas en aorta y vasos supraaórticos. No se identifican linfonodos mediastínicos aumentados de tamaño. No se observan lesiones óseas infiltrativas ni destructivas evidentes en el esqueleto torácico.

IMPRESIÓN DIAGNÓSTICA:
Estudio sin evidencia de diseminación torácica de primario conocido. Leve ateromatosis aórtica y de vasos supraaórticos.